Descripción de hallazgos:
Vía aérea principal permeable. No se observa focos de condensación. Algunas opacidades lineales basales bilaterales de aspecto atelectásico. Imagen aislada de enfisema en el segmento basal anterior del lóbulo inferior derecho. Nódulo subpleural sólido en el segmento lateral del lóbulo inferior izquierdo de 4 mm (imagen 78). Dos pequeños nódulos pulmonares derechos de 3 mm (imágenes 24 y 57). No se observa engrosamientos ni derrame pleural. Corazón de tamaño normal. No se observa engrosamiento ni derrame pericárdico. Vasos mediastínicos de trayecto normal. Como variante anatómica se observa nacimiento aórtico de la arteria vertebral izquierda. No se observa linfonodos mediastínicos o hiliares aumentados de tamaño. El esqueleto torácico no presenta lesiones óseas traumáticas ni destructivas. Algunos cambios degenerativos en la columna dorsal.

Impresión:
Nódulos pulmonares bilaterales de naturaleza indeterminada.